Tomografía computada de tórax
Descripción de hallazgos: Examen técnicamente adecuado, con buena opacificación de la arteria pulmonar y de sus ramas principales. No se observan defectos de llene en el árbol arterial pulmonar compatibles con trombos Tronco de la arteria pulmonar de calibre normal, mide 23 mm No se identifican focos de condensación ni nódulos pulmonares sospechosos. Finas bandas atelectásicas subsegmentarias en ambas bases pulmonares. Árbol traqueo-bronquial principal permeable. Superficies pleurales y pericardio sin alteraciones. Corazón de tamaño conservado, sin signos de sobrecarga ventricular derecha. Grandes vasos mediastínicos de calibre y trayecto conservados. No se identifican adenopatías en mediastino. Esqueleto torácico sin lesión de aspecto destructivo ni infiltrativo evidentes.
Impresión diagnóstica: Examen sin evidencia de tromboembolismo pulmonar.